HALLAZGOS:
Árbol traqueo-bronquial principal permeable. No se identifican focos de condensación ni nódulos sospechosos. Superficies pleurales y pericardio sin alteraciones. Corazón de tamaño normal. Grandes vasos mediastínicos de trayecto y calibre normales. No se observan linfonodos mediastínicos aumentados de tamaño. Esqueleto torácico sin lesiones traumáticas ni infiltrativas evidentes. Hemangiomas en cuerpo vertebral de T3 y T5. Incidentalmente se identifica aerobilia y dilatación de la vía biliar, visible en estudio previo. Quiste y cálculo renal derechos.

IMPRESIÓN DIAGNÓSTICA:
Examen sin hallazgos significativos.